TC de tórax

Hallazgos:
Vía aérea principal permeable. Bronquiectasias quísticas en el segmento anterior del lóbulo superior izquierdo No se observa focos de condensación. Atelectasias subsegmentarias en el LM y segmento anterior del LSI. Nódulos pulmonares en el segmento superior del LII y ápico-posteiror del LSI (imágenes 134 y 93) que miden 10 y 9 mm de diámetro, de bordes irregulares, que retraen levemente el parénquima pulmonar adyacente, de aspecto cicatricial Pequeños nódulos pulmonares bilaterales calcificados, de aspecto benigno. Superficies pleurales y pericardio sin alteraciones. Corazón de tamaño normal. Principales vasos mediastínicos de calibre y trayecto normales. El tronco de la arteria pulmonar mide hasta 29 mm de diámetro. Calcificaciones del anillo mitral. Ateromas calcificados en el arco aórtico y arterias coronarias. No se observa adenopatías mediastínicas. En imágenes de abdomen superior se observa clips de colecistectomía, dilatación de la vía biliar de hasta 12 mm de diámetro y quiste renal derecho. No se observa lesiones

Impresión:
Opacidades nodulares superiores bilaterales de aspecto cicatricial, que dado los antecedentes de la paciente pueden corresponder a secuelas de TBC.. Bronquiectasias quísticas aisladas en el lóbulo superior izquierdo. Aterosclerosis aórtica y coronaria.